Tomografía computada de tórax
Hallazgos: Árbol tráqueo-bronquial principal permeable. Pulmones bien insuflados, pequeña atelectasia periférica basal derecha. No se observan nódulos sospechosos. No se observa derrame pleural. No se observa linfonodos mediastínicos aumentados de tamaño. Grandes vasos mediastínicos de trayecto y calibre normal. Corazón de tamaño normal.
Impresión: Pequeña atelectasia del LID.